Hallazgos: Árbol tráqueo-bronquial principal permeable. Pulmones poco insuflados, sin imágenes de condensación ni nódulos sospechosos. Atelectasias redondas del lóbulo medio y del lóbulo inferior derecho, sin cambios. Leve derrame pleural derecho, con signos de loculación, de menor cuantía. Corazón de tamaño normal. No se observa derrame pericárdico. Grandes vasos mediastínicos de trayecto y calibre normal. No se observa linfonodos mediastínicos aumentados de tamaño.
Impresión: Derrame pleural derecho leve, con signos de loculación, de menor cuantía que en estudio previo. Atelectasias redondas derechas, sin cambios significativos.